Informe de TC de tórax
Hallazgos: Vía aérea principal permeable. Enfisema pulmonar paraseptal con algunas bulas en los lóbulos superiores y focos de engrosamiento pleural apicales retráctiles, sin cambios. Persisten nódulos pulmonares bilaterales sin cambios significativos en número ni tamaño. No se observa focos de condensación. Derrame pleural laminar derecho. Grandes vasos mediastínicos permeables y de calibre conservado. Catéter yugular izquierdo con extremo distal en vena cava superior. Corazón de tamaño normal. No se observa derrame pericárdico. Linfonodos mediastínicos menores de 10 mm. Esqueleto torácico sin lesiones infiltrativas.
Impresión diagnóstica: Derrame pleural laminar derecho. Resto del examen sin cambios respecto a estudio previo.